Hallazgos: Árbol tráqueo-bronquial principal permeable. Condensación con broncograma aéreo y opacidades en vidrio esmerilado que comprometen el segmento basal anterior del lóbulo inferior izquierdo. Pequeño foco de relleno alveolar periférico en el segmento superior del LID. Pequeñas bandas atelectásicas en bases pulmonares. Superficies pleurales y pericardio sin alteraciones. Corazón de tamaño normal. Grandes vasos mediastínicos de trayecto y calibre normales. No se observan linfonodos mediastínicos aumentados de tamaño. Linfonodos hiliares derechos levemente aumentados de tamaño. Esqueleto torácico sin lesiones traumáticas infiltrativas evidentes. Ascenso de la cúpula diafragmática derecha.
Impresión diagnóstica: Foco de condensación en el segmento basal anterior del lóbulo inferior izquierdo, de probable origen infeccioso.